TC de tórax
Hallazgos: Ascenso gastrico por la región anterior del mediastino con anastomosis superior. Proceso destructivo en la articulación externo clavicular izquierda, expansivo con reacción ósea esclerótica, compatible con un cuadro inflamatorio infeccioso a este nivel. La piel anterior y adyacente a esta lesión se observa engrosada y moderadamente aumentada de densidad. En el mediastino no se observan colecciones ni burbujas aéreas. Corazón de tamaño normal. Leve derrame pericárdico. Aorta ascendente mide 32 mm y la descendente 25 mm. El tronco de la arteria pulmonar principal mide 24 mm. Linfonodos mediastínicos de tamaño normal, menores de 10 mm. Tráquea y bronquios permeables de calibre normal. Enfisema pulmonar centro lobulillar y paraseptal mayor en las regiones superiores. Condensación en ambos lóbulos inferiores, mayor a izquierda con opacidades nodulares en vidrio esmerilado de distribución peribronquial principalmente en el lóbulo superior izquierdo. Leve derrame pleural izquierdo.
Impresión: Signos de ostiomielitis esternal con compromiso de la articulación esterno clavicular. Condensación pulmonar bilateral mayor a izquierda compatible con neumonia. Leve derrame pleural izquierdo. Leve derrame pericárdico.